Tomografía computada de tórax
Hallazgos: Árbol traqueo bronquial principal permeable. Algunas imágenes de impactación mucosa en lóbulo medio. Pulmones sin imágenes de condensación. Se ha resuelto la opacidad nodular focal en el segmento basal posterior del lóbulo inferior derecho descrita en estudio previo. Actualmente se observa un aumento atenuación en vidrio esmerilado en esta zona. En la base del hemitórax izquierdo persite leve aumento de densidad en vidrio esmerilado y opacidades lineales. En el lóbulo medio aparece un pequeño foco periférico en vidrio esmerilado y bandas parenquimatosas. Nódulo de 4 mm en el segmento lateral del lóbulo medio, de contorno bien delimitado y homogéneo, de leve mayor tamaño que en estudios anteriores (imagen 169). Pequeños nódulos calcificados en el lóbulo superior derecho, benignos. Tenue opacidad periférica en vidrio esmerilado en el segmento anterior del lóbulo superior derecho, sin cambios con respecto a estudios previos. Opacidades en banda y líneas subpleurales asociadas a algunas bronquiectasias por tracción paravertebrales derechas en relación a osteofitos. No se observa derrame pleural. Mínima cantidad de líquido pericárdico. Corazón de tamaño normal. Grandes vasos mediastínicos son de trayecto y calibre normal. Algunas placas hipodensas en aorta descendente, pequeñas calcificaciones parietales en arco aórtico. Calcificaciones en arterias coronarias. Linfonodos mediastínicos de tamaño normal. No se observan lesiones infiltrativas en esqueleto torácico.
Impresión diagnóstica: Nódulo del lóbulo medio de leve mayor tamaño que en estudios anteriores. Resolución del foco de condensación basal posterior derecho. Aparición de un pequeño foco periférico en vidrio esmerilado en el lóbulo medio.